Informe de TC de tórax

Descripción de hallazgos:
Árbol traqueo-bronquial principal permeable. No se observa focos de condensación ni nódulos sospechosos. Bandas atelectásicas subsegmentarias lingular y en lóbulos inferiores. Opacidades reticulares subpleurales bilaterales en zona declive, probablemente por hipoinsuflación. No se observa derrame pleural ni pericárdico. Corazón de tamaño normal. Grandes vasos mediastínicos de calibre conservado. Ateromatosis aórtica, de vasos supraaórticos y coronarias. No se observan linfonodos mediastínicos mayores de 10 mm. Pequeño foco de esclerosis de 10 mm en la cabeza humeral izquierda, de aspecto no agresiva. Cambio degenerativo en la columna dorsal.

Impresión:
Ateromatosis aórtica, de vasos supraaórticos y coronarias. Pequeña lesión esclerótica en cabeza humeral izquierda, de aspecto no agresiva.